Informe de TC de tórax

Descripción de hallazgos:
Examen técnicamente adecuado, con buena opacificación de la arteria pulmonar. No se observa defectos de llene en el árbol arterial pulmonar compatible con trombos. Tronco de la arteria pulmonar de calibre normal, mide 23 mm. Cámaras cardíacas de tamaño conservado, con relación VD/VI menor a 1. Superficie pericárdica sin alteraciones. Aorta torácica permeable y de calibre normal. Linfonodos paracardíaco derecho y mamario interno derecho de 6 mm (previamente 4 mm). Árbol traqueo-bronquial principal permeable. No se observa foco de condensación ni nódulos. Bandas atelectásicas en los lóbulos inferiores y medio. No hay derrame pleural. En el esqueleto torácico no se observa lesiones óseas destructivas. Reservorio de quimioterapia en la región pectoral derecha con extremo distal del catéter en vena cava superior.

Impresión:
Examen sin evidencias de tromboembolismo pulmonar. Discreto aumento de tamaño de linfonodos paracardíaco y mamario interno derechos.